Hallazgos: Árbol traqueobronquial principal permeable. No se identifica imágenes de condensación ni nódulos. Banda atelectásica lingular. Superficies pleurales y pericardio sin alteraciones. Corazón de tamaño normal. Grandes vasos mediastínicos de trayecto y calibre normales. La arteria pulmonar mide 27 mm. No se observa linfonodos mediastínicos aumentados de tamaño. Fractura en el segmento lateral del 7° arco costal derecho, no desplazada, que compromete ambas corticales, en relación a lesión osteolítica de márgenes escleróticos en el arco costal, de aspecto no agresivo. No se identifica otras lesiones en el esqueleto torácico.
Impresión: Fractura no desplazada del 7° arco costal derecho en hueso patológico, en relación a lesión ósea de aspecto no agresivo, que puede corresponder a una displasia fibrosa.